TC de tórax

Hallazgos:
Examen técnicamente adecuado. Masa pulmonar predominantemente hiliar derecha que comprime pero no oblitera ni trombosa la arteria pulmonar principal derecha y la rama lobar para el lóbulo medio. Se identifica un trombo intraluminal en una rama subsegmentaria de la rama para el segmento basal posterior del lóbulo inferior izquierdo. Tronco de la arteria pulmonar de 24 mm de diámetro. Cámaras cardiacas de tamaño conservado, con relación VD/VI < 1. Grandes vasos mediastínicos sin alteraciones. Múltiples linfonodos mediastínicos aumentados de tamaño, hasta 23 mm. Compromiso tumoral de ambas pleuras, mayor a derecha. No se identifica derrame pleural ni neumoperitoneo. Árbol traqueo-bronquial principal permeable. Algunas atelectasia subsegmentarias bibasales, opacidades en vidrio esmerilado peribroncvasculares, bialterales, mayor a izquierda, sin imágenes de condensación ni nódulos. Esqueleto torácico sin lesiones traumáticas ni infiltrativas evidentes.

Impresión:
TEP subsegmentario basal posterior izquierdo, sin signos de sobrecarga derecha. Gran masa hiliar derecha de aspecto neoplásico compatible con diagnóstico de referencia, comprime pero no ocluye la arteria principal pulmonar derecha. Múltiples focos de opacidades en vidrio esmerilado, pueden corresponder a focos inflamatorios versus compromiso neoplásico.